DESCRIPCIÓN DE HALLAZGOS: Tráquea y bronquios principales permeables. En el segmento apical del lóbulo superior derecho se observa una opacidad irregular de 1,3 cm, con retracción del parénquima pulmonar adyacente y tractos fibrosos, que en el estudio precedente (diciembre de 2009), solamente se veía representada por un tracto lineal. No observo otros nódulos pulmonares sospechosos. No observo derrame pleural. Atelectasias planas en ambas bases pulmonares. En el mediastino no se observa adenopatías, moderada ateromatosis aórtica asociada a elongación de ésta manteniendo un calibre normal. Corazón de tamaño normal. No observo alteraciones pericárdicas.
IMPRESIÓN: Lesión periférica del lóbulo superior derecho que se sugiere controlar con TC en 2 o 3 meses. Atelectasias bibasales.